Informe de TC de tórax
Descripción de hallazgos: Tráquea y bronquios principales permeables. Pulmones poco insuflados, en el lóbulo inferior izquierdo ya no es visible en el nódulo que fue descrito. Pequeño nódulo residual, de 3 mm en lóbulo inferior izquierdo (imagen 69). No observo foco de condensación. Aorta torácica de calibre normal, con ateroma severo del arco, a placas de superficie irregular parcialmente calcificadas. Calcificación leve de la válvula aórtica. Calcificación coronaria leve. Corazón de tamaño normal. No observo derrame pleural ni derrame pericárdico. No observo adenopatías mediastínicas. Fractura consolidada del cuerpo del esternón. Fenómenos degenerativos en la columna dorsal.
Impresión: Ateromatosis con placas de alto riesgo del arco aórtico. Resolución del nódulo de mayor tamaño del lóbulo inferior izquierdo, lo que sugiere naturaleza inflamatoria. Pequeño nódulo residual en lóbulo inferior izquierdo, inespecífico.